ANTECEDENTES:
Control neoplasia de laringe.

HALLAZGOS:
Cánula traqueal bien situada. Tráquea y bronquios permeables. Bandas atelectásicas basales bilaterales. No se observan focos de condensación o nódulos sospechosos. Enfisema pulmonar leve de predominio paraseptal Pleura normal. Aorta de trayecto y calibre conservado. Placas de ateroma la pared aórtica y arterias coronarias. Arteria pulmonar de calibre conservado. Corazón de tamaño normal. Linfonodos mediastínicos e hiliares de tamaño normal. No se observan adenopatías adyacentes a la pared de la tráquea cervical. Estructura ósea sin lesiones destructivas o infiltrativas.

IMPRESIÓN DIAGNÓSTICA:
Examen sin hallazgos sugerentes de diseminación intratorácica.